Informe de TC de tórax

Hallazgos:
Artefactos de movimiento cardiaco y respiratorio, lo que limita la evaluación. No se observa defectos de llene sugerentes de trombos en la circulación pulmonar. Defecto de llene lineal periférico en la vena yugular interna izquierda, sugerente de trombosis parcial recanalizada. No se logra evaluar completamente extensión proximal por ausencia de opacificación de vena subclavia izquierda. Aorta y tronco de la arteria pulmonar de calibre normal, esta última mide 23 mm. No se observa flap de disección, pseudoaneurismas ni signos de sangrado activo. Cámaras cardiacas de tamaño conservado, con relación VD/VI < 1. No se demuestra derrame pericárdico. No se observa adenopatías mediastínicas ni hiliares. Pulmones hipoinsuflados. Focos de vidrio esmerilado bilaterales inespecíficos. Moderado derrame pleural bilateral, asociado a atelectasia completa del los lóbulos inferiores. No se observa realce pleural ni signos de tabicación. Esqueleto torácico sin lesiones traumáticas ni infiltrativas evidentes. Abundante liquido libre en abdomen superior.

Impresión diagnóstica:
Moderado derrame pleural bilateral, con atelectasia de los lóbulos inferiores. Focos de vidrio esmerilado bilaterales inespecíficos, posiblemente inflamatorios. Trombo lineal en la vena yugular interna izquierda. Ascitis.